Descripción de hallazgos:
Tubo traqueal con lumen permeable, a 35 mm de la carina. Opacidades difusas en vidrio esmerilado perihiliares y peribroncovasculares en los lóbulos superiores, asociadas a focos de condensación y atelectasia de los lóbulos inferiores y segmentos posteriores de los lóbulos superiores. Pequeño nódulo calcificado de 4 mm en el segmento anterior del LSD, de aspecto benigno. Imagen quística de 18 mm en el segmento posterior de LSD, Derrame pleural bilateral de moderada cuantía. Corazón levemente aumentado de tamaño, a expensas de la aurícula izquierda. Calcificaciones coronarias. No se observa derrame pericárdico. Grandes vasos mediastínicos de calibre y trayecto conservado. Placas ateromatosas calcificadas de pared aórtica y tronco braquicefálico. Catéteres venosos centrales derecho e izquierdo con extremos distales en vena cava superior. No se observan linfonodos mediastínicos aumentados de tamaño. Sonda enteral avanzada al estómago. No se observa lesiones óseas destructivas en el esqueleto torácico.

Impresión diagnóstica:
Condensación y atelectasia de lóbulos inferiores, que impresionan de origen inflamatorio - infeccioso. Vidrio esmerilado bilateral, que puede ser de origen inflamatorio o estar en contexto de edema pulmonar. Derrame pleural bilateral moderado. Leve cardiomegalia. Ateromatosis aórtica, coronaria y del tronco braquiocefálico.